Tomografía computada de tórax

Descripción de hallazgos:
Vía aérea principal permeable. No se observan focos de condensación. Extensas opacidades pulmonares nodulares centrolobulillares en vidrio esmerilado difusas bilaterales, distribuidas principalmente en las regiones medias y superiores. Pequeña imagen quística en el vértice pulmonar derecho de 4 mm. No se observa derrame pleural ni neumotórax. Grandes vasos mediastínicos de trayecto y calibre conservados, con placas de ateroma parietales aórticas y de tronco supraaórticos. Corazón aumentado de tamaño. Calcificaciones en arterias coronarias. Linfonodos mediastínicos de tamaño normal. Catéter venoso yugular derecho con extremo en vena cava superior. Aumento difuso de tamaño de la glándula tiroides. Imágenes focales hipodensas de aspecto quístico en el segmento hepático VI y riñón izquierdo, de 13 y 22 mm respectivamente.

Impresión:
Opacidades nodulares centrolobulillares pulmonares bilaterales según lo descrito con aspecto de compromiso infeccioso. Cardiomegalia. Ateromatosis cálcica aórtica, de troncos supraaórticos y de arterias coronarias. Bocio difuso.